Hallazgos:
Vía aérea central permeable. Estabilidad del número y tamaño de los nódulos pulmonares bilaterales (al menos 16) distribuidos al azar en todos los segmentos. No se observa focos de condensación. Tampoco hay evidencia derrame pleural ni neumotórax. Corazón de tamaño normal. Calcificaciones de las arterias coronarias. Grandes vasos mediastínicos de trayecto calibre normales. Placas ateroma calcificadas en el arco aórtico, aorta descendente y troncos supraaórticos. No se observa adenopatías mediastínicas, hiliares ni axilares. Reservorio de quimioterapia en el espesor del tejido celular subcutáneo de la región pectoral derecha con catéter cuyo extremo distal se ubican vena cava superior. No se observa lesiones óseas infiltrativas. Cambios degenerativos multisegmentarios de la columna dorsal, articulaciones manubrio esternal y esternoclaviculares.

Impresión diagnóstica:
Estabilidad en el número y tamaño de los nódulos pulmonares. Ateromatosis aortocoronaria y de troncos supraaórticos.